Descripción de hallazgos:
Pequeño foco irregular de gas en aurícula derecha y vena cava superior que pueden guardar relación con trombos. En vena cava superior se observan adosados a los catéteres venosos. Bandas atelectásicas y pequeños focos en cuña subpleurales en lóbulos inferiores ¿secuelas de eventos embólicos?. Areas de atenuación en vidrio esmerilado en ambos pulmones, de interpretación incierta. Impresionan corresponder sólo a hipoventilación. Cánula de traqueostomía bien posicionada. Vía aérea principal permeable. Grandes vasos mediastínicos de calibre normal. El tronco de la arteria pulmonar mide 26 mm.

Impresión:
Imágenes sospechosas de trombo en VCS y AD.